HALLAZGOS: Árbol tráqueo-bronquial principal permeable. Grandes vasos mediastínicos de calibre normal. Arteria vertebral izquierda con origen en aorta. Imagen hipodensa en lumen de rama interlobar de arteria pulmonar derecha, así como de ramas segmentarias apical y anterior del LSD, y de segmentos basales anterior y lateral del LID. Pulmones bien insuflados, sin imágenes de condensación ni nódulos. Densidades lineales basales, probablemente atelectásicas. No se observa derrame pleural. No se observa linfonodos mediastínicos aumentados de tamaño. Corazón de tamaño normal.
IMPRESIÓN: Tromboembolismo pulmonar